TC de tórax
Descripción de hallazgos: Vía aérea principal permeable. No se observa condensaciones ni nódulos pulmonares sospechosos. Pequeños nódulos calcificados, benignos. Superficie pleural lisa, sin derrame. Grandes vasos mediastínicos permeables. Aumento de calibre del tronco arteriaL pulmonar, mide 36 mm. Placas de ateroma parcialmente calcificadas parietales aórticas, varias de superficie ulcerada en el arco y aorta descendente. Corazón de tamaño normal, no se observa derrame pericárdico. No se observa adenopatías. Pequeña hernia hiatal por deslizamiento. Esqueleto torácico sin lesiones. Focos de enostosis en cabezas humerales.
Impresión: Sin evidencia de diseminación secundaria. Dilatación de la arteria pulmonar. Ateromatosis aórtica.